INFORME DE TC DE TÓRAX

HALLAZGOS:
Tráquea y bronquios permeables y de calibre conservado. No se observan focos de consolidación pulmonar ni nódulos. Pequeña opacidad redondeada, aplanada en el lóbulo superior derecho, probablemente residual. Superficies pleurales normales. Grandes vasos de configuración normal. La aorta ascendente mide 26 mm y la descendente 20 mm. La arteria pulmonar principal mide 20 mm. Arterias bronquiales normales Corazón de tamaño normal. Linfonodos mediastínicos sin alteración.

IMPRESIÓN:
Examen sin hallazgos significativos.